TOMOGRAFÍA COMPUTADA DE TÓRAX

HALLAZGOS:
Tráquea y bronquios principales permeables. Pulmones adecuadamente insuflados. No se identifica imágenes de condensación. Leve enfisema paraseptal. Ha aparecido una lesión predominantemente quística subpleural en el segmento basal anterior del lóbulo inferior derecho de aproximadamente 20 mm, asociada a un nódulo excéntrico sólido de 7 mm, esta lesión determina leve retracción del parénquima y la pleura adyacentes. Nódulo pulmonar en segmento anterior del lóbulo inferior derecho con atenuación de vidrio esmerilado de 7 mm (imagen 115), sin cambios. No han aparecido otros nódulos. No se identifica derrame pleural. Corazón de tamaño normal. Leve derrame pericárdico, de leve mayor cuantía. Grandes vasos mediastínicos de trayecto conservados. Persiste dilatación de la rama izquierda de la arteria pulmonar, de similar magnitud. La arteria pulmonar principal es de calibre normal. Ateromatosis calcificada aórtica, coronaria izquierda y de vasos supraaórticos. No se identifica linfonodos mediastínicos mayores de 10 mm. Esqueleto torácico sin lesiones de aspecto agresivo. Hernia de Bochdalek bilateral con protrusión de tejido adiposo, no complicadas.

IMPRESIÓN:
Aparición de lesión pulmonar quística con componente sólido en lóbulo inferior derecho, de naturaleza indeterminada, se sugiere controlar de 6-12 meses. Nódulo pulmonar subsólido superior derecho, sin cambios. Leve derrame pericárdico, algo mayor que en examen previo. Ateromatosis aórtica, coronaria y de vasos supraaórticos.